TC de tórax
Descripción de hallazgos: Leve derrame pleural derecho residual, mayor en la región basal. Banda atelectásicas derechas, la mayor de ellas en el segmento superior del lóbulo inferior. No se observa derrame pleural izquierdo. Grandes vasos de trayecto y calibre conservado. Corazón aumentado de tamaño. Pericardio sin alteraciones. Linfonodos hiliares y mediastínicos de tamaño normal.
Impresión: Leve derrame pleural derecho residual. Bandas atelectásicas.